Tomografía computada de tórax

Hallazgos:
El árbol traqueobronquial principal se observa permeable. Las estructuras vasculares mediastínicas no presentan alteraciones. No se observa linfonodos mediastínicos aumentados de tamaño. Cámaras cardíacas de tamaño normal. Insuflación pulmonar adecuada. No se observa nódulos pulmonares. Hernia hiatal.